TOMOGRAFÍA COMPUTADA DE TÓRAX

HALLAZGOS:
Árbol tráqueo bronquial principal permeable. En el parénquima pulmonar no observo nódulos, áreas de condensación ni signos de compromiso intersticial. No hay evidente derrame pleural. En el mediastino no se observa adenopatías. No hay derrame pleural, ni pericárdico. Grandes vasos mediastínicos de calibre normal.

IMPRESIÓN:
Examen sin evidencias de extensión intra toráxica de su enfermedad de base.